INFORME DE TC DE TÓRAX

HALLAZGOS:
Árbol tráqueo-bronquial principal permeable. Grandes vasos mediastínicos de trayecto y calibre normal. Pulmones bien insuflados, sin imágenes de condensación. Múltiples nódulos pulmonares distribuidos al azar, de distintos tamaños y densidades que han disminuido en tamaño al comparar con estudio previo, a modo de ejemplo, dos de ellos más grandes que previamente median 9 y 8 mm (LII y LSD) actualmente miden 6 mm. Otro del segmento posterior del LID que medía 7 mm actualmente mide 4 mm. Ha desaparecido el derrame pleural observado en examen previo. No se observa linfonodos mediastínicos aumentados de tamaño. Corazón de tamaño normal. Nódulo tiroídeo derecho, bien delimitado, de aprox. 1.2 cm. Ateromatosis aortica. Nódulo de pared torácica, anterior a manubrio esternal que medía 23 mm actualmente mide 20 mm. Persiste el compromiso óseo metastático. Circulación venosa colateral por la pared torácica izquierda y el mediastino.

IMPRESIÓN:
Disminución de tamaño de nódulos pulmonares y regresión del derrame pleural. Disminución de tamaño de nódulo de la pared torácica Lesiones óseas secundarias. Nódulo tiroídeo derecho.